TC de tórax
Antecedentes: Neoplasia gástrica etapa IV de quimioterapia. Se compara con tomografía del 1 de octubre de 2019.
Hallazgos: Vía aérea permeable. Secreciones mucosas bronquiales en el lóbulo medio y língula. Se han resuelto las opacidades de relleno alveolar y en vidrio esmerilado de los lóbulos inferiores. El nódulo subpleural basal derecho ha aumentado levemente de tamaño, mide 10 mm en este control (medía 9 mm) y el nódulo del lóbulo inferior derecho, que medía 6 mm mide 7 mm en este control (imagen 283). Un nódulo del lóbulo superior derecho no ha cambiado significativamente de tamaño (imagen 52). Bulla apical derecha. Leve neumotórax apical. Aorta y arteria pulmonar sin variaciones. Aneurisma sacular del cayado aórtico. Corazón de tamaño normal. Calcificación de la pared lateral del VI y tenue en el septo. Linfonodos hiliares y mediastínicos sin cambios. Estructura ósea sin lesiones.
Impresión: Leve neumotórax apical derecho. Calcificación de la pared lateral del VI. Resolución de los focos de condensación en los lóbulos inferiores. Nódulo pulmonar y subpleural en el LID de leve mayor tamaño. Nódulo superior derecho sin cambios.